Hallazgos:
Árbol traqueo-bronquial principal permeable. Pulmones adecuadamente insuflados, no se observa imágenes de condensación. Se observan al menos 13 nódulos pulmonares, de hasta 5 mm, de contorno bien delimitados y homogéneos. Superficies pleurales y pericardio sin alteraciones. Corazón de tamaño normal. Calcificaciones coronarias y a nivel de la válvula aórtica. Grandes vasos mediastínicos de calibre y trayecto conservado. Calcificaciones parietales en arco aórtico y aorta descendente. No se observa linfonodos hiliares mediastínicos aumentados de tamaño. Esqueleto torácico sin lesiones traumáticas ni infiltrativas evidentes. Foco de enostosis en cabeza humeral derecha.

Impresión diagnóstica:
Nódulos pulmonares bilaterales que pueden estar en el contexto de su antecedente clínico (neumoconiosis). Ateromatosis coronaria y aórtica. Se sugiere controlar.